TC DE TÓRAX

HALLAZGOS:
Árbol traqueo-bronquial principal permeable. Nódulos pulmonares bilaterales. En ambos ápices se observan opacidades nodulares de hasta 23 mm. Focos de condensación y atelectasias pasivas basales subsegmentarias derechas y en los segmentos basales izquierdos de mayor cuantía respecto a examen previo. Derrame pleural leve a moderado izquierdo y leve a derecha, de mayor cuantía que en examen previo. Corazón de tamaño normal, sin derrame pericárdico. Grandes vasos mediastínicos de trayecto y calibre normales. Se observa una adenopatía paraesofágica izquierda de 12 mm y en el ligamento gastrohepático de 13 mm. Endoprótesis esofágica bien situada, recientemente instalada, con extremo en estómago, con engrosamiento parietal excéntrico de aspecto neoplásico en esófago distal de hasta 24 mm de grosor. En relación al esófago distal, en el mediastino posterior izquierdo, se identifica una colección hidroaérea de 50 x 76 x 63 mm de diámetros transverso, antero-posterior y longitudinal respectivamente, mayor que en estudio previo. Tiroides aumentada de tamaño en forma difusa , con nódulos de hasta de 23 mm en lóbulo tiroideo izquierdo. Esqueleto torácico sin lesiones traumáticas ni infiltrativas evidentes.

IMPRESIÓN:
Neoplasia esofágica con endoprótesis bien situada. Colección hidroaérea en mediastino posterior izquierdo de mayor tamaño que en estudio previo. Nódulos pulmonares bilaterales posiblemente secundarios. Derrame pleural bilateral y atelectasias pasivas, de mayor tamaño que en estudio previo. Nódulos tiroideos bilaterales.